Tomografía computada de tórax

Hallazgos:
Árbol traqueo-bronquial principal permeable. No se observa imágenes de condensación ni nódulos sospechosos. No se identifica derrame pleural ni pericárdico. Corazón de tamaño normal. Grandes vasos mediastínicos de calibre y trayecto normales. Leve ateromatosis aórtica y de vasos supraaórticos. No se observa linfonodos mediastínicos aumentado de tamaño. Esqueleto torácico sin lesiones infiltrativas. Cuerpo óseo corticado de 5 mm adyacente a la apófisis espinosa de C7. Hernia hiatal por deslizamiento, con ascenso del fondo gástrico al tórax.

Impresión diagnóstica:
Examen sin evidencias de diseminación torácica. Ateromatosis aórtica y de vasos supraaórticos. Hernia hiatal.